Tomografía computada de tórax
Antecedentes: Masa en hombro derecho hace 1 mes. Dolor, no fumador, sin golpe en la zona. Hallazgos Árbol traqueo bronquial principal permeable Pulmones adecuadamente insuflados, no se observan imágenes de condensación pulmonar Nódulo y opacidades nodulares subpleurales bilaterales, la mayor de ellas de 7 mm en el segmento anterior del lóbulo superior derecho (imagen 207). Algunas imágenes nodulares en el tejido adiposo extra pleural del hemitórax derecho sugerente de adenopatías. Aorta de trayecto y calibre conservado. Arteria pulmonar de calibre normal. Corazón de tamaño normal. Adenopatías mediastínicas e hiliares bilaterales de estructura heterogénea, la de mayor tamaño paratraqueal izquierdo de 19 mm. Esófago de grosor conservado. Masa de aspecto neoplásico en la región escapular derecha de 13 x 12 cm que compromete principalmente los músculos infraespinoso, subescapular y la estructura ósea de la escápula a este nivel. Hacía anterior contacta con una masa lobulada de 10 x 7 cm que impresiona corresponder a adenopatías confluentes de la región axilar y que se ubica también ocupando la región retropectoral. Esta masa hace cuerpo con la masa escapular previamente descrita y ambas con la pared torácica, sin signos sugerentes de invasión costal. Arteria axilar se observa permeable y la vena axilar disminuida significativamente el calibre.
Impresión diagnóstica: Masa de aspecto agresivo en la región pectoral-escapular derecha. Indispensable estudio histológico. Adenopatías mediastínicas e hiliares metastásicas. Nódulos subpleurales bilaterales inespecíficos.